INFORME DE TC DE TÓRAX
HALLAZGOS: Vía aérea principal permeable. No se observa focos de condensación ni nódulos pulmonares mayores de 3 mm. No se observa derrame pleural. Grandes vasos mediastínicos de trayecto conservado. Corazón de tamaño normal. Linfonodos mediastínicos de tamaño normal. Imagen hipodensa en la cabeza humeral izquierda de aproximadamente 38 mm., de bordes esclerótico, de aspecto no agresivo.
IMPRESIÓN DIAGNÓSTICA: Examen sin evidencias de diseminación intra torácica.